Informe de TC de tórax
Hallazgos: Árbol tráqueo-bronquial principal permeable. Bronquiectasias cilíndricas y varicosas en el segmento anterior del lóbulo superior derecho, el que se encuentra completamente atelectásico. En el segmento lateral del lóbulo medio se identifica a algunas bronquiectasias asociadas a una banda parenquimatosa parcialmente calcificada. Patrón en mosaico pulmonar bilateral, que en fase espirativa se acentúa, con características de atrapamiento aéreo. No se observa imágenes de condensación ni nódulos sospechosos. Superficies pleurales sin alteraciones. No se observa derrame pleural. Corazón impresiona aumentada de tamaño de forma global. Prótesis en anillo mitral. Calcificación en arteria coronaria descendente anterior. Vasos mediastínicos de trayecto y calibre conservados. El tronco de la arteria pulmonar mide 27 mm de diámetro y la aorta ascendente en el mismo nivel de 30 mm. Calcificaciones aórticas y de troncos supraaórticos. No se observa linfonodos mediastínicos aumentados de tamaño. Foco esclerótico en el cuerpo vertebral de T1, inespecífico. Disminución de altura multisegmentaria cuerpos vertebrales cervicales, de aspecto degenerativo. Dispositivo marcapasos sobre el músculo pectoral mayor izquierdo, con dos electrodos cuyos extremos distales se ubican en aurícula derecha y ventrículo derecho. Asas de alambre de esternotomía continuas. Clips metálicos mediastínicos. Nódulos hipodensos en el lóbulo tiroideo derecho de hasta 19 mm. Nódulos hipodensos hepáticos de aspecto quístico, el mayor en el segmento hepático II de 17 mm. Cicatrices renales izquierdas. Calcificaciones puntiformes en el cuerpo pancreático.
Impresión: Bronquiectasias a derecha y signos tomográficos de bronquiolitis constrictiva. Atelectasia cicatricial parcial del lóbulo superior derecho. Cardiomegalia. Ateromatosis cálcica aórtica, de arterias coronarias y vasos supra aórticos.